HALLAZGOS: Se logra adecuado contraste a nivel de arteria pulmonar y ramas segmentarias. Persiste el defecto de llene incompleto de la rama arterial para el segmento medial del lóbulo medio, el cual es excéntrico y se asocia a imagen de aspecto nodular. Se observa paso de contraste hacia rama distal subsegmentaria. Arteria pulmonar a nivel de la bifurcación de calibre normal. Cámaras cardiacas de tamaño normal, sin desviación de septo y con relación VD/VI menor a 1. Grandes vasos del mediastino permeables y de calibre conservado. Árbol tráqueo-bronquial principal permeable. Nódulo polilobulado irregular periférico basal izquierdo de 17 mm asociado a retracción pleural. Atelectasias subsegmentaria basal izquierda. No se observa derrame pleural Adenopatías mediastínicos la mayor de la región subaórtica con los caracteres de una masa de hasta 28mm. Linfonodos hiliares bilaterales de hasta 7 mm. Adenopatías cervicales inferiores, supraclaviculares y axilares derechos de hasta 22 mm, sin cambios. Catéter central izquierdo con extremo distal en vena innominada. Lesiones osteolíticas en cuerpos vertebrales y esternón, destacando dos lesiones con componente de partes blandas en T5 y L4, sin cambios.
IMPRESIÓN: Defecto de llene parcial de la rama de la arteria pulmonar para el segmento medial. Puede corresponder a una compresión extrínseca por un nódulo adyacente, pareciendo menos posible que corresponda a un evento tromboembólico. No presenta variaciones significativas en relación a estudio previo. Nódulo pulmonar izquierdo, con aspecto de implante secundario. Adenopatías cervicales inferiores, supraclaviculares y axilares derechas, mediastínicas e hiliares bilaterales. Lesiones osteolíticas en columna vertebral y esternón que pueden ser de origen secundario.